Tomografía computada de tórax
Descripción de hallazgos: Tráquea y grandes bronquios permeables, de calibre normal. Pulmones poco insuflados, banda de atelectasia subsegmentaria en ambos campos pulmonares de predominio a derecha. Se han resuelto focos de consolidación del lóbulo superior derecho. Derrame pleural laminar bilateral. Corazón y vasos mediastínicos de calibre normal, moderada calcificación del arco aórtico y arterias coronarias. No observo alteraciones del pericardio. Hernia hiatal por deslizamiento sin evidencia de complicación. Adenopatías paratraqueales izquierdas de 11 mm no confluentes. No se demostró lesiones óseas destructivas. Defecto de elementos posteriores vertebrales dorsales bajos.
Impresión: Adenopatías mediastínicas, atelectasias basales de predominio a derecha. Ateromatosis aórtica. Resolución de consolidación del lóbulo superior derecho.